Antecedentes clínicos:
Bronquiectasias, secuela de TBC. Tos crónica. No se cuenta con exámenes previos.

Hallazgos:
Árbol traqueo- bronquial principal permeable, con engrosamiento parietal. Algunas secreciones en tráquea y bronquio fuente derecho e impactaciones mucosas en bronquios distales, especialmente del lóbulo inferior izquierdo. No se identifica focos categóricos de condensación. Opacidad nodular sólida de 21 mm en el segmento basal posterior del lóbulo inferior derecho. Nódulo sólido de 8 mm en el segmento posterior del lóbulo superior derecho (imagen 117). Leve dilatación bronquiolar y bandas parenquimatosas retráctiles con pequeñas calcificaciones en los lóbulos superiores, de aspecto secuelar. Tenue vidrio esmerilado centrolobulillar confluente en el lóbulo inferior izquierdo. Pequeños nódulos y micronódulos agrupados en el segmento basal posterior del lóbulo inferior derecho, algunos calcificados, asociados a bandas parenquimatosas. No se identifica derrame pleural ni pericárdico. Corazón de tamaño normal. Grandes vasos mediastínicos de trayecto y calibre normales. El tronco de la arteria pulmonar mide 26 mm. No se identifica adenopatías mediastínicas ni hiliares. El estudio con ventana ósea no muestra lesiones torácicas traumáticas ni destructivas. Quistes parapiélicos en riñón izquierdo.

Impresión:
Compromiso inflamatorio de la vía aérea pequeña en lóbulos inferiores, con algunos cambios fibróticos a derecha, pudiera ser de origen infeccioso o estar dado por fenómenos de aspiración crónica. Nódulos pulmonares derechos de naturaleza indeterminada. Cambios de aspecto secuelar pulmonares en lóbulos superiores.